Informe de TC de tórax
Antecedentes clínicos: Sospecha de tromboembolismo pulmonar, enfermedad renal crónica en hemodiálisis. Se cuenta con tomografía reciente del mismo día.
Hallazgos: Adecuado contraste de la arteria pulmonar y sus ramas. Defecto de lleno en rama subsegmentaria apical del lóbulo superior derecho compatible con trombo. Tronco arterial pulmonar de calibre normal. Leve aumento de las atelectasias en banda bibasales. Resto del estudio sin variaciones significativas.
Impresión: Tromboembolismo pulmonar subsegmentario apical derecho, sin signos de sobrecarga ventricular.